INFORME DE TC DE TÓRAX

HALLAZGOS:
Árbol traqueo bronquial principal permeable. En el parénquima pulmonar se observa áreas de condensación con importante disminución de volumen que comprometen segmentos basales de ambos lóbulo inferiores, impresionan corresponde más que nada atelectasias pasivas. Derrame pleural bilateral de leve cuantía. No observo signos de enfermedad pulmonar intersticial. Nódulo de 4 mm en el segmento anterior del lóbulo superior izquierdo. Nódulo de 4 mm en límite entre segmento anterior y posterior del lóbulo superior derecho. Aorta torácica y arteria pulmonar de calibre normal. Corazón de tamaño normal. Leve incremento de la densidad del tejido adiposo mediastínico supra aórtico, sin observar colecciones. Vía venosa central por vía subclavia izquierda con extremo distal a nivel de la vena cava superior. En los cortes que incluyen abdomen se advierte hepatomegalia importante.

IMPRESIÓN:
Opacidades pulmonares parenquimatosas bi basales, que impresionan corresponder a atelectasias pasivas. Derrame pleural bilateral de leve cuantía. Nódulos pulmonares de aspecto tomográfico indeterminado.